Tomografía computada de tórax
Hallazgos: Adecuado contraste de arteria pulmonar y ramas principales. No se observa defecto de llenes sugerentes de trombos. El tronco de la arteria pulmonar mide aproximadamente 27 mm. Corazón de tamaño conservado, con una relación VD-VI menor de 1. Aorta torácica de calibre normal. Linfonodos mediastínicos de tamaño normal. Vía aérea principal permeable. Condensación y atelectasia parcial de lóbulos inferiores y língula. No se observa derrame pleural. Aumento de tamaño del hígado, especialmente del lóbulo izquierdo, con contornos nodulares.
Impresión: Examen sin evidencias de tromboembolismo pulmonar. Condensación y atelectasia parcial de los lóbulos inferiores. Signos de daño hepático crónico.